TC de tórax
Descripción de hallazgos: Tráquea y grandes bronquios permeables, de calibre normal. Parénquima pulmonar bien expandido, con finas opacidades reticulares periféricas de predominio basal que no han variado. Se han resuelto las áreas de relleno alveolar periféricas, especialmente en lóbulo inferior derecho, sin aparición de opacidades pulmonares nuevas. No observo nódulos pulmonares sospechosos. Superficies pleurales, pericardio sin alteraciones. Corazón y grandes vasos del mediastino de calibre y trayecto normal, no se demostró adenopatías mediastínicas. En la estructura ósea persisten varias imágenes líticas sin compromiso cortical vertebrales, y una imagen mixta en el séptimo arco costal posterior izquierdo, de aspecto inespecífico y que no han variado respecto a control previo.
Impresión: No han aparecido nódulos pulmonares ni adenopatías mediastínicas sospechosas. Discreta alteración pulmonar intersticial sin caracteres de especificidad y que no ha variado respecto a estudio previo. Resolución de opacidades de relleno alveolar que eran visibles en estudio previo. Lesiones óseas de predominio líticas según lo descrito, que no han variado.